DESCRIPCIÓN DE HALLAZGOS: No se logra adecuada opacificación de arteria pulmonar y sus ramas. No se identifican imágenes sugerentes de trombos intraluminales. Arteria pulmonar levemente aumentada calibre aproximadamente de 29mm. Relación ventrículo derecho/ventrículo izquierdo menor a 1. Falta de representación de vena cava superior derecha secundaria a la presencia de un conglomerado de adenopatías pretraqueales, paratraqueales derechos y subcarinales que también produce compresión parcial del bronquio fuente derecho. Adenopatías prevasculares, la mayor de 2 cm de diámetro. Desarrollo de abundante circulación venosa colateral a nivel axilar y subclavio derecho. Leve derrame pleural asociada a pequeñas condensaciones atelectásicas bibasales. Leve derrame pericardico Corazón de tamaño normal.
IMPRESIÓN: Hallazgos descritos compatibles con un síndrome de vena cava superior secundario a compresión por un conglomerado de adenopatías mediastínicas. Examen negativo para TEP (examen técnicamente insuficiente por falta de aporte de medio de contraste).. Leve derrame pleural asociada a pequeñas condensaciones atelectásicas bibasales. Leve derrame pericardico